Hallazgos: Vía aérea principal permeable. Se ha retirado el tubo traqueal. No se observa focos de condensación. Atelectasias subsegmentarias bilaterales. Enfisema pulmonar derecho, sin cambios. Leve derrame pleural bilateral, a derecha ha aparecido un pequeño lóculo de aproximadamente 33 x 21 mm en la región basal. Grandes vasos mediastínicos permeables. Catéter yugular derecho con extremo distal insinuado en aurícula derecha. Corazón sin cambios. Algunos linfonodos mediastínicos e hiliares derechos de hasta 11 mm. Nódulos subcutáneos en la pared torácica anterior sin cambios. Esqueleto torácico sin lesiones infiltrativas. Sonda enteral avanzada a abdomen.
Impresión: Leve derrame pleural bilateral, con pequeño lóculo derecha. Resto sin cambios significativos.